Hallazgos: Tubo traqueal bien posicionado. Tráquea y bronquios principales permeables. Se ha hecho evidente extensa consolidación de ambos lóbulos inferiores, con bronquios permeables. Opacidades en vidrio esmerilado y focos pequeños de relleno alveolar, algunos nodulares, en lóbulos superiores, que no eran evidentes en estudio previo. Leve derrame pleural bilateral. Corazón de tamaño global conservado. Grandes vasos del mediastino de trayecto habitual. Ateromatosis cálcica aórtica y coronaria. Sonda enteral por esófago torácico con extremo distal a nivel gástrico. Vía venosa yugular derecha y subclavia derecha, con extremo distal insinuado en aurícula derecha.
Impresión: Se han hecho evidentes extensos focos de condensación en lóbulos inferiores, y relleno alveolar parcial en lóbulos superiores, sugerente de neumonía multifocal, en su diagnóstico diferencial se incluye distress respiratorio, y hemorragia alveolar.